Informe de TC de tórax
Hallazgos: En la región de los planos profundos del cuello y superficial derecho se observa moderado enfisema que se extiende también rodeando la glándula tiroides, extendiéndose al tejido celular subcutáneo de la base del cuello y al mediastino, disecando las estructuras anatómicas a este nivel. No se observan colecciones. Escasa cantidad de gas en el tejido adiposo extrapleural bilateralmente. Tráquea y bronquios principales permeables y de calibre normal. No se observan focos de condensación. Banda atelectásica basal izquierda. Grandes vasos de configuración y calibre conservado. Corazón de tamaño normal. En el árbol arterial pulmonar no se observan defectos de llene ni imágenes aéreas en su interior que sugieran una embolia. Cavidades izquierdas, aorta y vasos supraaórticos permeables. Glándulas suprarrenales normales. Incidentalmente se visualiza un cálculo en el riñón izquierdo de 2 -3 mm.
Impresión: Moderado neumomediastino, enfisema cervical y subcutáneo. No se observan signos de embolia.